TC DE TÓRAX
HALLAZGOS: Aorta torácica de calibre y trayecto conservados en todos sus segmentos. Calcificaciones moderadas en los velos de la válvula aortica. Placas de ateroma parcialmente calcificadas en aorta torácica en su porción ascendente, arco aórtico y descendente, de superficie irregular en aorta descendente. Arteria subclavia derecha aberrante, como variante anatómica. Arteria polar renal superior izquierda. Segmento Medida (mm) Anillo valvular aórtico 22 x 30 Porción sinusal 34 x 32 x 32 Unión sino-tubular 25 x 25 Aorta ascendente proximal 34 x 36 Aorta ascendente distal 31 x 30 Arco aórtico transverso 29 x 30 Arco aórtico distal 26 x 27 Istmo 25 x 23 Aorta descendente 24 x 23 Aorta infradiafragmática 23 x 21 Aorta a la altura del tronco celíaco 21 x 20 Aorta a la altura de la arteria mesentérica superior 19 x 20 Aorta a la altura de las arterias renales 16 x 15 Aorta infrarrenal 15 x 16 Tronco de la arteria pulmonar de 34 mm de diámetro. Corazón de tamaño aumentado, con crecimiento de las cámaras izquierdas; el VI mide aproximadamente 57 mm de diámetro. Calcificaciones del anillo mitral. Extensa ateromatosis de arterias coronarias. Linfonodos mediastínicos de tamaño normal. Derrame pleural laminar derecho. No se observa derrame pericárdico. Árbol traqueo-bronquial principal permeable. Pulmones sin imágenes de condensación ni nódulos sospechosos. Patrón de atenuación en mosaico bilateral con menor calibre de estructuras vasculares en áreas hipodensas. Esqueleto torácico sin lesiones. Pequeño nódulo hipodenso tiroideo derecho de 11 mm. Nódulo suprarrenal izquierdo sólido de 19 mm.
IMPRESIÓN DIAGNÓSTICA: Algunos signos tomográficos de hipertensión pulmonar. Cardiomegalia con dilatación de cámaras izquierdas. Ateromatosis aortocoronaria. Nódulo sólido suprarrenal izquierdo. Derrame pleural laminar derecho.